TC DE TÓRAX
HALLAZGOS: Vía aérea principal permeable. Los nódulos en vidrio esmerilado del segmento superior del lóbulo inferior derecho y del segmento ápico posterior del lóbulo superior izquierdo no presentan variaciones significativas con respecto a examen previo, miden 24 y 7 mm. No se observa aparición de nuevos nódulos. No se observa focos de condensación. No hay derrame ni engrosamientos pleurales. Corazón y grandes vasos mediastínicos sin cambios. No se observa adenopatías mediastínicas. Pequeño hemangioma del cuerpo vertebral T10. Pequeña hernia diafragmática posterior derecha con contenido adiposo. Presencia de escaso tejido tímico en el mediastino anterior.
IMPRESIÓN: Nódulos en vidrio esmerilado persistentes, con lesión dominante en lóbulo inferior derecho. Se sugiere estudio histológico.